TC DE TÓRAX
DESCRIPCIÓN DE HALLAZGOS: Árbol traqueo bronquial principal permeable. Remisión parcial de los focos de condensación en ambos lóbulos superiores. Foco de condensación basal izquierdo algo mayor respecto a estudio anterior. Bronquiectasias y engrosamiento de paredes bronquiales, asociado a zonas de mayor transparencia con vasos de menor calibre, compatible con bronquiolitis constrictiva secundaria. Moderado derrame pleural derecho, sin cambios con examen previo. Grandes vasos mediastínicos de calibre normal. Derrame pericárdico de moderada cuantía, sin cambios significativos. Calcificaciones parietales aórticas. Corazón aumentado de tamaño. Calcificación de arterias coronarias. Adenopatías mediastínicas paratraqueales y subcarinales de hasta 15 mm.
IMPRESIÓN: Focos de condensacion de lobulos superiores de menor cuantia y basal izquierda levemente mayor respecto a examen anterior. Enfisema pulmonar y bronquiectasias, asociadas a fenomenos de enfermead de la via aerea pequeña. Derrame pleural derecho y derrame pericardico sin cambios. Ateromatosis cálcica aortica y de coronarias.